TC de tórax

Hallazgos:
Examen técnicamente adecuado, con buena opacificación del tronco arterial pulmonar y sus ramas. No se observa defectos de llene intraluminales en el árbol arterial pulmonar sugerente de trombos. El tronco de la arteria pulmonar mide 28 mm. Corazón de tamaño normal. Restantes vasos mediastínicos de trayecto y calibre normales. No se observa linfonodos mediastínicos ni hiliares aumentadas de tamaño. Pleura y pericardio sin alteraciones. Tráquea y bronquios principales permeables. No se observa focos de condensación pulmonar. Granuloma calcificado en el segmento basal anteromedial del lóbulo inferior izquierdo, de 7 mm (Imagen 192), benigno. Tenues opacidades en vidrio esmerilado periféricas en el lóbulo inferior derecho, asociadas a mínima dilatación bronquiolar, que persisten en adquisición en prono. No se observa lesiones óseas traumáticas ni destructivas. Hernia hiatal por deslizamiento. Divertículos de colon, no complicados.

Impresión diagnóstica:
Sin evidencias de tromboembolismo pulmonar. Hernia hiatal. Mínimos cambios fibróticos pulmonares basales derechos.